Descripción de hallazgos:
Vía aérea principal permeable. Pequeña opacidad pulmonar triangular periférica en el lóbulo superior derecho, que puede ser de origen hipoventilatorio. Pequeños nódulos subpleurales (4) de hasta 4 mm en el lóbulo inferior izquierdo. Imágenes aisladas enfisema paraseptal en el pulmón derecho. Derrame pleural derecho leve, sin signos de complicación. El tronco arteria pulmonar se encuentra permeable y de calibre normal, sin embargo la rama pulmonar izquierda está dilatada, alcanzado un diámetro de 39 mm. Restantes vasos del mediastino de calibre normal, con placas de ateroma parietales aórticas y en troncos supraaórticos. Corazón aumentado de tamaño, a expensas de las cámaras derechas. No se observa derrame pericárdico. Linfonodos mediastínicos de tamaño normal. No se observa adenopatías axilares. Tiroides pequeña, algo heterogénea. Aumento de la densidad de las partes blandas de la pared torácica inferior y de la región mamaria derecha. Alambres de esternotomía continuos. Acuñamiento del cuerpo vertebral L1. Secuelas de fractura del quinto arco costal anterior derecho.

Impresión:
Leve derrame pleural derecho. Signos de hipertensión pulmonar. Pequeños nódulos pulmonares izquierdos, de aspecto no agresivo. Signos de edema de la pared torácica inferior y de la mama derecha. Acuñamiento de L1.